Informe de TC de tórax
Antecedentes clínicos: Neo oculto.
Descripción de hallazgos: Tráquea y bronquios permeables. Nódulos pulmonares bilaterales, el mayor de ellos de 13 mm ubicado en el segmento medial del lóbulo medio (imagen 79). Algunos de los nódulos se observan alargados e impresionan corresponder a lesiones endobronquiales. No se observa derrame pleural ni focos de condensación. Aorta torácica y arteria pulmonar de calibre normales. Corazón de tamaño normal. Adenopatías hiliares derechas, de hasta 25 mm de diámetro, heterogéneas con uso de contraste endovenoso. Adenopatía cervical inferior izquierdo de 10 mm en el eje menor. No se observan lesiones óseas.
Impresión: Nódulos pulmonares bilaterales compatibles con metástasis. Adenopatías hiliares derechas. Adenopatía cervical inferior izquierda.